Informe de TC de tórax

Antecedentes clínicos:
Cardiopatía coronaria.

Hallazgos:
Vía aérea principal permeable. No se observa focos de condensación ni nódulos pulmonares sospechosos. Nódulo calcificado subpleural basal derecho, benigno. Lóbulo de la ácigos como variante anatómica. No se observa derrame pleural. Grandes vasos mediastínicos de calibre conservado. No se observa calcificaciones en la raíz aórtica ni en aorta ascendente tubular. Cámaras cardíacas de tamaño no evaluable. Calcificaciones en arterias coronarias. Marcapasos en región pectoral izquierda con electrodos con extremos en aurícula y ventrículo derechos en rama venosa tributaria del seno coronario. Esqueleto torácico sin lesiones infiltrativas.

Impresión:
Ateromatosis coronaria.